TOMOGRAFÍA COMPUTADA DE TÓRAX
HALLAZGOS: Se logra adecuado contraste a nivel de arteria pulmonar y ramas segmentarias. No se observan defectos de llene sugerentes de trombos. Arteria pulmonar a nivel de la bifurcación de calibre normal, mide 23 mm. Cámaras cardiacas de tamaño normal, sin desviación de septo y con relación VD/VI menor a 1. Grandes vasos mediastínicos de trayecto y calibre normal. Árbol tráqueo-bronquial principal permeable. Bandas atelectásicas bibasales bilaterales. No se observa derrame pleural ni pericárdico. No se observa linfonodos mediastínicos mayores de 10 mm. Se visualiza parcialmente colección hidroaérea en lecho vesicular con elementos de hemostasis, de 51 x 31 mm en este examen, con extensión a espacio perihepático anterior derecho, asociado a aumento de la atenuación del tejido adiposo circundante.
IMPRESIÓN DIAGNÓSTICA: Examen negativo para tromboembolismo pulmonar. Colección hidroaérea asociado a elementos de hemostasis en lecho vesicular.